Descripción de hallazgos: Tráquea y bronquios principales permeables. Nódulo mixto de 6 mm en el LSI (imagen 97), con componente sólido de 3 mm. No se observa signos de enfermedad intersticial. Grandes vasos del mediastino de calibre conservado. Corazón de tamaño normal. No se visualiza derrame pericárdico. No hay derrame pleural. No se identifican adenopatías mediastínicas ni hiliares. Esqueleto torácico sin lesiones de aspecto agresivo. Leve espondilosis dorsal
Impresión: Pequeño nódulo pulmonar mixto. Se sugiere control.